Hallazgos:
Árbol traqueo-bronquial principal permeable. Múltiples áreas de atenuación en vidrio esmerilado, de distribución periférica y peribroncovascular, bilaterales, difusas, algunas de ellas condensantes, mayor a derecha y en el lóbulo medio. No se identifican nódulos sospechosos. Nódulo calcificado de 5 mm en el lóbulo medio. Superficies pleurales y pericardio sin alteraciones. Corazón de tamaño normal. Grandes vasos mediastínicos de trayecto y calibre normales. No se observan linfonodos mediastínicos aumentados de tamaño. Esqueleto torácico sin lesiones de aspecto agresivo.

Impresión:
Focos de vidrio esmerilado bilaterales sospechosos de neumonía por COVID-19. El diagnóstico diferencial incluye otras neumonías virales. Nódulo calcificado lóbulo medio, aspecto benigno.